Tomografía computada de tórax
Antecedentes clínicos: Estudio de trasplante hepático. Se compara con tomografía del 15 de septiembre de 2018.
Descripción de hallazgos: Vía aérea principal permeable. No se observa focos de condensación ni nódulos pulmonares de carácter sospechoso. Tampoco se observa derrame pleural. Grandes vasos mediastínicos permeables y de calibre conservado. Corazón de tamaño normal, no se observa derrame pericárdico. Pequeña hernia hiatal por deslizamiento. No se observa adenopatías. Tiroides aumentada de tamaño, con nódulos hipodensos bilaterales. Esqueleto torácico sin lesiones destructivas.
Impresión diagnóstica: Bocio nodular. Pequeña hernia hiatal.